INFORME DE TC DE TÓRAX
DESCRIPCIÓN DE HALLAZGOS: Examen técnicamente adecuado, con buena opacificación de la arteria pulmonar y sus ramas. Defecto de llene en la arteria segmentaria posterior del LSD, interlobar ipsilateral con extensión a las rama segmentaria lateral del LM, lobar inferior y sus ramas segmentarias respectivas. No se identifica imágenes de condensación sugerentes de infarto pulmonar ni nódulos sospechosos. Tronco de la arteria pulmonar mide 23 mm de diámetro. Cámaras cardiacas de tamaño conservado, con relación VD/VI < 1. Drenaje venoso pulmonar anómalo del LSD a la vena cava superior, ya descrito en estudio previo, sin cambios. Restantes vasos del mediastino de calibre normal. No se observan linfonodos mediastínicos aumentados de tamaño. Derrame pleural bilateral, moderado a izquierda y de leve cuantía a derecha. Atelectasias pasivas subtotal del lóbulo inferior izquierdo y parcial del lóbulo inferior derecho. Leve neumomediastino. Corazón de tamaño normal. Leve derrame pericárdico. Vía aérea principal permeable. No se identifica lesiones de carácter infiltrativo en esqueleto torácico. Catéter venoso central izquierdo de inserción periférica, con extremo distal en vena cava superior. Catéter de quimioterapia con reservorio en región pectoral derecha con extremo distal de su catéter en vena cava superior. Pequeños nódulos mamarios bilaterales con calcificación excéntrica, sin cambios. Cambios post gastrectomía total, asociado a moderados neumoperitoneo, clips quirúrgicos en hemiabdomen superior y enfisema de las partes blandas de la pared toracoabdominal posterolateral izquierda.
IMPRESIÓN: Tromboembolismo pulmonar de aspecto agudo de la rama segmentaria del LSD, arteria interlobar derecha, arteria segmentaria lateral del LM, lobar inferior y de sus ramas segmentarias, sin imágenes sugerentes de infarto pulmonar. No se observan signos de sobrecarga derecha. Leve a moderado derrame pleural bilateral, mayor a izquierda, asociado a atelectasias pasivas subtotal del lóbulo inferior izquierdo y parcial del lóbulo inferior derecho. Leve derrame pericárdico. Leve neumomediastino. Resto del estudio sin cambios significativos.